TOMOGRAFÍA COMPUTADA DE TÓRAX

HALLAZGOS:
Se logra adecuado contraste a nivel de arteria pulmonar y ramas segmentarias. No se observan defectos de llene sugerentes de trombos. Arteria pulmonar a nivel de la bifurcación de calibre normal. Grandes vasos mediastínicos de trayecto y calibre normales. Cámaras cardiacas de tamaño normal, sin desviación de septo y con relación VD/VI menor a 1. Árbol tráqueo-bronquial principal permeable. Pulmones bien insuflados, sin imágenes de condensación ni nódulos. No se observa derrame pleural. No se observa linfonodos mediastínicos aumentados de tamaño. Nódulo tiroideo izquierda de 5 mm. Clips quirúrgicos en lecho vesicular.

IMPRESIÓN:
Examen sin evidencia de tromboembolismo pulmonar. Nódulo tiroideo izquierdo.